INFORME DE TC DE TÓRAX

HALLAZGOS:
Árbol traqueo-bronquial principal permeable. Fenómenos hipoventilatorios en ambas bases pulmonares. No se observan imágenes de condensación. No se identifican nódulos de aspecto sospechoso. No se observa derrame pleural ni pericárdico. Corazón de tamaño normal. Grandes vasos mediastínicos de trayecto y calibre normales. No se observan linfonodos mediastínicos aumentados de tamaño.

IMPRESIÓN:
Fenómenos hipoventilatorios en ambas bases pulmonares. Resto del estudio sin hallazgos de significado patológico.